Informe de TC de tórax
Descripción de hallazgos: Vía aérea principal permeable. Resolución prácticamente completa de las opacidades en vidrio esmerilado visualizadas previamente, persiste algunas muy tenues principalmente periféricas bilaterales. No se observan focos de condensación ni nódulos sospechosos. Pequeños nódulos calcificados benignos. Superficies pleurales sin alteraciones. Corazón de tamaño normal. Pericardio fino. Grandes vasos mediastínicos de trayecto y calibre normales. Lipoma paracavo sin cambios. No se observa adenopatías mediastínicas ni axilares. Esteatosis hepática difusa. No se identifican lesiones óseas de aspecto agresivo.
Impresión diagnóstica: Resolución prácticamente completa de los focos neumónicos visualizados previamente. Resto sin cambios significativos que consignar.